TC de tórax
Hallazgos: Árbol traqueo-bronquial principal permeable. Leve engrosamiento de las paredes bronquiales, con algunas impactaciones mucosas en la vía aérea distal, mayor en los lóbulos inferiores. No se observa focos de condensación. Opacidades en vidrio esmerilado peribronquiolares en los segmentos anterior del lóbulo superior derecho, medial del lóbulo medio y basal medial del lóbulo inferior derecho. Pequeño nódulo de 2 mm en segmento basal lateral del lóbulo inferior izquierdo. No se observa nódulos mayores de 4 mm. Superficies pleurales y pericardio sin alteraciones. Corazón de tamaño normal. Calcificaciones en las arterias coronarias. Grandes vasos mediastínicos de trayecto y calibre normales. No se observan linfonodos mediastínicos aumentado de tamaño. Esqueleto torácico sin lesiones traumáticas ni destructivas.
Impresión: Tenues opacidades en vidrio esmerilado pulmonares bilaterales que pueden ser de origen inflamatorio. Ateromatosis coronaria.